Tomografía computada de tórax

Hallazgos:
Árbol traqueo-bronquial principal permeable. Algunas bronquiectasias varicosas y cilíndricas de predominio en el LII. Opacidades en vidrio esmerilado peribroncovasculares Atelectasia completa del LID y LM. atelectasias subsegmentarias en LSD y LII. Lesión calcificada en el LSD de 11 mm, que determina retracción del parénquima adyacente, de aspecto secuelar. No se identifica nódulos pulmonares sospechosos. Derrame pleural derecho moderado, asociado a engrosamiento pleural circunferencial y difuso con múltiples imágenes nodulares hipervasculares de hasta 25 mm de diámetro. Corazón de tamaño normal. Calcificaciones en arterias coronarias y en válvula aortica. Leve derrame pericárdico. Grandes vasos mediastínicos de trayecto y calibre normales. Ateromatosis cálcica aortica. No se observa linfonodos mediastínicos mayores de 10 mm. Esqueleto torácico sin lesiones infiltrativas evidentes. Masa hipervascular en el tercio medio del riñón derecho de 43 mm de diámetro mayor. con extensión tumoral a la vena renal ipsilateral y compromiso parcial de la vena cava.

Impresión:
Masa renal derecha con trombosis tumoral parcial de la vena renal , considerar CCR. Engrosamiento pleural nodular y moderado derrame pleural ipsilateral, compatibles con implantes secundarios. Bronquiectasias cilindricas, no complicadas Leve derrame pericárdico. Ateromatosis aorto-coronaria.